TC DE TÓRAX

DESCRIPCIÓN DE HALLAZGOS:
Vía aérea principal permeable, secreciones en el lumen de la tráquea, tubo traqueal con extremo distal a 34 mm de la carina. Dilatación bronquial cilíndrica difusa, de predominio basal, mayor que en examen previo. El compromiso pulmonar difuso bilateral similar en extensión, sin embargo, en las regiones anteriores y anterolaterales de los lóbulos superiores el vidrio esmerilado ha sido reemplazado por condensaciones; estas condensaciones se asocian a dilatación bronquial y disminución de volumen en el segmento anterior de lóbulo superior derecho y en el lóbulo medio. Al vidrio esmerilado de los restantes segmentos se ha agregado leve engrosamiento septal. Leve enfisema pulmonar paraseptal. No ha aparecido derrame pleural ni neumotórax. Sonda enteral avanzada en fondo gástrico. Catéter central periférico derecho con extremo distal en vena subclavia derecha y catéter central derecho con extremo distal insinuado en vena cava superior. Grandes vasos mediastínicos de calibre conservado. Placas de ateroma calcificadas parietales aórticas. Corazón de tamaño normal, no se observa derrame pericárdico. Linfonodos mediastínicos de tamaño normal, algunos linfonodos mediastínicos e hiliares derechos calcificados. Sin lesiones óseas de carácter agresivo. Calcificación de 7 mm en el seno renal izquierdo.

IMPRESIÓN DIAGNÓSTICA:
Similar extensión el compromiso pulmonar difuso bilateral, con aparición de condensaciones en ambos lóbulos superiores y algunos signos de organización anterolaterales en el pulmón derecho. Ateromatosis aórtica. Nefrolitiasis izquierda no obstructiva.